Descripción de hallazgos:
Tubo orotraqueal. Tráquea y bronquios principales permeables. Los bronquios segmentarios basales de ambos lóbulos inferiores se encuentran parcialmente ocupados. Engrosamiento bronquial bilateral. Foco de condensación de los segmentos basal posterior y basal medial del lóbulo inferior derecho. Foco de condensación - atelectasia de segmento basal anteromedial del lóbulo inferior izquierdo. Nódulo pulmonar sólido 9 mm en el segmento anterior de lóbulo superior izquierdo, sin cambios (imagen 99). Leve derrame pleural bilateral. Corazón impresiona aumentado de tamaño. Leve derrame pericárdico. Grandes vasos mediastínicos de trayecto calibre normales. No se identifican linfonodos mediastínicos ni hiliares aumentados de tamaño. Esqueleto torácico sin lesiones óseas traumáticas ni de aspecto agresivo.

Impresión:
Focos de condensación basales bilaterales, mayor a derecha. . Leve derrame pleural bilateral. Nódulo pulmonar sólido del lóbulo superior izquierdo, sin cambios. Leve derrame pericárdico.